Hallazgos: Árbol tráqueo-bronquial principal permeable. Distorsión de las estructuras broncovasculares del hilio derecho por atelectasia cicatricial del lóbulo superior que compromete fundamentalmente sus segmentos posterior y apical, posiblemente secundaria a neumonitis actinica. No se observa nódulos pulmonares sospechosos. Grandes vasos mediastínicos de trayecto y calibre normal. Pulmones bien insuflados, sin imágenes de condensación ni nódulos. No se observa derrame pleural. No se observa linfonodos mediastínicos aumentados de tamaño. Corazón de tamaño normal.
Impresión diagnóstica: Atelectasia cicatricial del lóbulo superior derecho Sin evidencias de diseminación intratorácica de su enfermedad de base.